Hallazgos:
Árbol traqueo-bronquial principal permeable. Pulmones adecuadamente insuflados, sin imágenes de condensación. Nódulo pulmonar alargado de 4 mm en el segmento anterior del LSD y subpleural de 6 mm en el segmento posterior del LSD. Superficies pleurales y pericardio sin alteraciones. Corazón de tamaño normal. Grandes vasos mediastínicos de trayecto y calibre normales. Leve ateromatosis cálcica del arco aórtico y de la aorta descendente. Linfonodos mediastínicos de tamaño normal. Esqueleto torácico sin lesiones. Nódulo hipodenso tiroideo derecho de 7 mm.

Impresión diagnóstica:
Examen sin evidencias de enfermedad pulmonar difusa. Pequeños nódulos pulmonares de naturaleza indeterminada. Leve ateromatosis cálcica aórtica.